Informe de TC de tórax
Hallazgos: Árbol traqueo-bronquial principal permeable. No se observa imágenes de condensación ni nódulos sospechosos. No se observa derrame pleural. Pequeña calcificación pleural lingular, inespecífica. Bandas atelectásicas en la língula. Pequeño quiste aéreo en el segmento lateral del lóbulo medio de 9 mm, inespecífico. Grandes vasos mediastínicos de calibre y trayecto normales. Ateromatosis aórtica leve. Leve dilatación de arterias bronquiales desde la aorta descendente proximal, hasta 3,8 mm. No se observa linfonodos mediastínicos aumentado de tamaño. No se observa lesiones óseas destructivas.
Impresión: Examen sin evidencia de diseminación torácica. Ateromatosis aórtica leve. Leve dilatación de arterias bronquiales.